TC de tórax

Descripción de hallazgos:
Árbol traqueo-bronquial principal permeable. Nódulo de 3 mm en segmento superior de lóbulo inferior derecho calcificado (imagen 128). Nódulo paracisural de 3 mm en segmento superior de lóbulo inferior izquierdo (imagen 124). Nódulos descritos de aspecto benigno y sin variación con respecto a estudio previo. Ya no se visualiza nódulo en vidrio esmerilado en segmento posterior del lóbulo superior derecho presente en tomografía previa. No observo focos de condensación. Superficies pleurales y pericardio sin alteraciones. Corazón de tamaño normal. Grandes vasos mediastínicos de trayecto y calibre normal. El tronco de la arteria pulmonar mide 31 mm. No observo linfonodos mediastínicos mayores a 10 mm. Esqueleto torácico sin lesiones destructivas. Espondilosis dorsal.

Impresión:
Sin evidencia de diseminación torácica.